HALLAZGOS: Vía aérea central permeable. Estructuras vasculares mediastínicas de trayecto normal. Leve dilatación de la aorta ascendente (38 mm). Cámaras cardíaca de tamaño normal. Pericardio fino. No se observa linfonodos mediastínicos aumento de tamaño. Nódulo poligonal de 7 mm en lóbulo medio, adosado a la cisura menor (imagen 132). Superficie pleural lisa. Pequeña hernia hiatal deslizante.
IMPRESIÓN DIAGNÓSTICA: Nódulo del lóbulo medio con características de linfonodo intrapulmonar. Pequeña hernia hiatal.